Tomografía computada de tórax

Descripción de hallazgos:
Árbol traqueo-bronquial principal permeable. Imágenes de vidrio esmerilado parcheado en forma difusa, bilateral, mayor a derecha, asociado a retículo intralobulillar con bronquiolectasias basales derechas. En el plano axial se observa distribución periférica y peribroncovascular, y en el eje craneocaudal no se identifica gradiente apicobasal evidente. Se observan 4 nódulos sólidos en los segmentos basales del LII, el mayor de ellos de 7mm. Superficies pleurales y pericardio sin alteraciones. Corazón de tamaño aumentado. Grandes vasos mediastínicos de trayecto y calibre normales. Calcificaciones parietales aórticas. No se observan linfonodos mediastínicos aumentados de tamaño. Esqueleto torácico sin lesiones traumáticas ni infiltrativas evidentes. Gruesa calcificación mamaria izquierda de 6 mm.

Impresión:
Enfermedad pulmonar difusa fibrosante, con patrón inconsistente con UIP. Entre los diagnósticos diferenciales considerar Neumonitis por hipersensibilidad, toxicidad por drogas y colagenopatías. Correlacionar con antecedentes clínicos. Nódulos pulmonares basales derechos, de aspecto inespecífico. Ateromatosis cálcica aórtica. Cardiomegalia.